Informe de TC de tórax

Hallazgos:
Calcificación en la zona de proyección de la vena cava superior, asociada a falta de permeabilidad de la vena cava superior y múltiples colaterales venosas con importante dilatación y tortuosidad de la vena ácigos y hemiácigos. Arteria pulmonar y sus ramas permeables. Aorta torácica de calibre y trayecto conservados. Calcificaciones parietales del arco aórtico. No se observa dilatación de las arterias bronquiales. Árbol tráqueo-bronquial principal permeable. Atelectasia de aspecto residual de los segmentos posterior del lóbulo superior derecho y del segmento superior del lóbulo inferior derecho. No se observan imágenes de condensación ni nódulos. No se observa derrame pleural. No se observa linfonodos mediastínicos aumentados de tamaño. Corazón de tamaño normal. Alambres de esternotomía en línea media.

Impresión diagnóstica:
Hallazgos compatibles con Síndrome de vena cava superior. Atelectasia de aspecto residual de los segmentos posterior del lóbulo superior derecho y del segmento superior del lóbulo inferior derecho. Ateromatosis cálcica aórtica.